Tomografía computada de tórax

Hallazgos:
En el territorio vascular pulmonar no se observan defectos de llene sugerentes de tromboembolismo pulmonar. Arteria pulmonar principal de calibre normal. Tráquea y bronquios principales permeables. No se observan focos de condensación ni nódulos. Superficies pleurales normales.

Impresión:
Examen negativo para tromboembolismo pulmonar. No se observan alteraciones definidas en el parénquima pulmonar.